INFORME DE TC DE TÓRAX
HALLAZGOS: Árbol traqueo-bronquial principal permeable. Parénquima pulmonar sin imágenes de condensación. Pequeño nódulo solido de 4 mm en el segmento superior del LID (imagen 100). Tenues densidades micronodulares centrolobulillares de predominio periférico en lóbulos superiores, posiblemente en relación con hábito tabáquico. Corazón de tamaño normal. No se observa derrame pericárdico. Grandes vasos mediastínicos de trayecto y calibre normales. Placas de ateroma parietales aórticas. Origen desde el cayado aórtico de la arteria vertebral izquierda. Linfonodos paratraqueales bilaterales de hasta 9 mm., con hilio graso conservado. No se observa derrame pleural. Esqueleto torácico sin lesiones óseas destructivas. Pequeño nódulo hipodenso tiroideo izquierdo de 5 mm.
IMPRESIÓN DIAGNÓSTICA: Nódulo pulmonar de aspecto indeterminado en el LID, sin cambios. Pequeño nódulo tiroideo izquierdo.